Tomografía computada de tórax

Hallazgos:
Examen técnicamente adecuado, con buena opacificación de la arteria pulmonar y sus ramas. No se observa defectos de llene en el árbol arterial pulmonar compatibles con trombos. Tronco de la arteria pulmonar de 26 mm de diámetro. Cámaras cardiacas de tamaño conservado, con relación VD/VI < 1. Grandes vasos mediastínicos sin alteraciones. No se observa linfonodos mediastínicos aumentados de tamaño. Superficies pleurales y pericardio sin alteraciones. Árbol traqueo-bronquial principal permeable, con leve engrosamiento difuso de las paredes bronquiales. Pulmones sin imágenes de condensación. Opacidades centrolobulillares mal definidas en vidrio esmerilado difuso, asociados a engrosamiento septal liso de predominio en ambas bases. Opacidad nodular peribroncovascular de 9 mm en el segmento basal posterior del lóbulo inferior derecho (imagen 210). Esqueleto torácico sin lesiones destructivas ni infiltrativas evidentes.

Impresión diagnóstica:
Examen sin evidencias de tromboembolismo pulmonar. Opacidades centrolobulillares en vidrio esmerilado difuso, hallazgos que pueden estar en contexto de hemorragia alveolar.